Informe de TC de tórax

Hallazgos:
Árbol traqueo-bronquial principal permeable. Reducción significativa de las zonas de ocupación del espacio aéreo multifocales bilaterales descritas en el estudio anterior, que actualmente presentan predominio de patrón en vidrio esmerilado peribroncovascular y periférico, con algunas discretas áreas de persistencia de condensación principalmente en los segmentos basales posteriores de los lóbulos inferiores, asociado a signos de disminución de volumen. No se observa nódulos sospechosos. Superficies pleurales y pericardio sin alteraciones. Corazón de tamaño normal. Grandes vasos mediastínicos de trayecto y calibre normales. Han desaparecido las adenopatías mediastínicas e hiliares. Esqueleto torácico sin lesiones traumáticas ni infiltrativas evidentes. Disminución difusa de la densidad hepática compatible con esteatosis.

Impresión:
Reducción significativa de las focos de condensación bilaterales y desaparición de las adenopatías hiliares y mediastínicas descritos en el estudio previo.